Descripción de hallazgos: Estudio limitado visualización por artefacto de movimiento. Árbol traqueo-bronquial principal permeable. Ha aumentado de derrame pleural bilateral, el cual es de mayor cuantía a izquierda, con atelectasias pasivas segmentarias de los lóbulos superiores e inferiores bilaterales. La masa del lóbulo superior izquierdo ha aumentado levemente de tamaño, mide 40 mm de diámetro máximo y provoca retracción de la superficie pleural y atelectasia segmentaria del lóbulo superior ipsilateral. Nódulos del lóbulo superior derecho, sin cambios respecto estudio previo. Leve derrame pericárdico. Corazón de tamaño aumentado. Grandes vasos mediastínicos de trayecto y calibre normales. Placas de ateromas calcificadas del arco aórtico y aorta descendente. Adenopatías mediastínicas subaórticas, hiliares izquierdas y subcarinales de hasta 11 mm. Algunos linfonodos mediastínicos calcificados. Esqueleto torácico sin lesiones.
Impresión: Moderado a severo derrame pleural bilateral mayor a izquierda, mayor que en estudio previo.. Masa del lóbulo superior izquierdo de mayor tamaño respecto a estudio previo, que provoca atelectasia del mismo lóbulo y retracción pleural. Leve derrame pericárdico. Adenopatías mediastínicas. Ateromatosis de la aorta.